TC de tórax
Hallazgos: Árbol tráqueo-bronquial principal permeable. Grandes vasos mediastínicos de trayecto y calibre normal. En la aorta, arteria subclavia izquierda y en el tronco arterial braquiocefálico derecho se observa algunas placas de ateroma calcificadas. Pequeño nódulo periférico de 6 mm en el segmento basal anterior del lóbulo inferior derecho, asociado a algunas densidades lineales e irregulares periféricas de aspecto intersticial. No se observa derrame pleural. Linfonodos paratraqueales superiores e inferiores, paraaórticos, aortopulmonares, prevasculares , subcarinales e hiliares bilaterales aumentados de tamaño, sin cambios con respecto a examen previo. Corazón de tamaño normal. Bazo de tamaño aumentado con diámetro mayor de 14 cms en el plano axial. Parénquima renal bilateral de aspecto atrófico, reemplazo por múltiples imágenes de aspecto quístico, algunas de ellas con calcificaciones en su pared.
Impresión: Linfonodos mediastínicos e hiliares aumentados de tamaño, sin cambios significativos en relación a examen previo. Pequeño nódulo pulmonar basal derecho e imágenes intersticiales periféricas adyacentes de aspecto inespecífico. Esplenomegalia leve. Atrofia renal bilateral con presencia de quistes, algunos con calcificaciones parietales. Ateromatosis de la aorta y de vasos supraaórticos.